Hallazgos:
Árbol traqueo-bronquial principal permeable. Pulmones sin imágenes de condensación ni nódulos de aspecto sospechoso. Superficies pleurales y pericardio sin alteraciones. Corazón de tamaño normal. Grandes vasos mediastínicos de trayecto y calibre normales. No se identifican linfonodos mediastínicos ni hiliares aumentados de tamaño. Las adenopatías axilares bilaterales descritas en estudio previo han disminuido significativamente de tamaño, la mayor de ellas mide 5 mm a izquierda. No se observan lesiones óseas traumáticas ni de aspecto agresivo. Reservorio de quimioterapia en tejido subcutáneo de región infraclavicular izquierda, con catéter con extremo distal en vena innominada, la que se encuentra disminuida de calibre, posiblemente por trombosis crónica. Catéter central derecho cuyo extremo distal se ubica en vena cava superior, con discreto aumento de densidad de los tejidos blandos de su trayecto.

Impresión:
Desaparición de las adenopatías hiliares y axilares previamente descritas.